Informe de TC de tórax
Descripción de hallazgos: Vía aérea principal permeable. No se observa imágenes de condensación. Nódulo pulmonar de 4 mm. en segmento apical del lóbulo superior derecho, sin cambios. Pequeños nódulos completamente calcificados para-cisurales bilaterales, benignos, sin cambios. No se observa derrame pleural ni neumotórax. Vasos mediastínicos de trayecto y calibre normales. Se observa defecto de contraste comprometiendo la vena subclavia derecha hasta la unión del la vena yugular ipsilateral, parece corresponder a artefacto de flujo, se puede corroborar con doppler. Corazón de tamaño normal. No se observa linfonodos mediastínicos mayores de 10 mm. Ya no se observa reservorio de quimioterapia. Cambios de aspecto postquirúrgicos a nivel del esófago distal, con signos de esófago entero-anastomosis.
Impresión: Nódulo pulmonar derecho de naturaleza indeterminada, sin cambios con respecto a estudio previo.